Tomografía computada de tórax
Descripción de hallazgos: Árbol tráqueo-bronquial principal permeable. Grandes vasos mediastínicos de trayecto y calibre normal. Pulmones bien insuflados, sin sombras de condensación ni nódulos. No se observa derrame pleural. No se observa linfonodos mediastínicos aumentados de tamaño. Corazón de tamaño normal. No se observa derrame peri cardico. No se observa rasgos de fractura. Signos de espondilosis dorsal multisegmentaria.
Impresión diagnóstica: Examen sin signos de lesion traumática.